Hallazgos: Parrilla costal sin alteraciones evidentes. Árbol tráqueo-bronquial principal permeable. Grandes vasos mediastínicos de trayecto y calibre normal. Arteria pulmonar de diámetro en el límite alto de lo normal, mide 30 mm. Calcificaciones parietales de la aorta y coronaria izquierda. Pulmones bien insuflados, sin imágenes de condensación. No se observan nódulos mayores de 3 mm. No se observa derrame pleural. No se observa linfonodos mediastínicos aumentados de tamaño. Corazón de tamaño normal. Nódulo hipodenso tiroideo derecho de 14 mm.
Impresión: Nódulo tiroideo derecho. Ateromatosis calcica de la aorta y coronaria izquierda.